TC de tórax
Descripción de hallazgos: Vía aérea central principal permeable. Leve engrosamiento bronquial en lóbulos superiores y en ambos lóbulos inferiores. No se identifican focos de condensación ni nódulos pulmonares sospechosos. Bandas parenquimatosas basales derechas de aspecto atelectásico. Corazón de tamaño normal. Dispositivo marcapasos en región pectoral izquierda, con extremo distal de uno de sus electrodos en aurícula derecha. El segundo electrodo ventricular derecho muestra su extremo distal trans apical con la punta en situación subepicardica. No se asocian colecciones, derrame pericárdico, ni cambios inflamatorios del tejido adiposo adyacente. Grandes vasos mediastínicos de calibre y trayecto conservado. Superficies pleurales sin alteraciones. No identifico adenopatías mediastínicas. Esqueleto torácico sin lesiones agresivas evidentes.
Impresión diagnóstica: Estudio sin hallazgos patológicos significativos. La posición del electrodo ventricular derecho impresiona trans apical, no asociado a signos de complicación actual.